Descripción de hallazgos:
Tráquea y bronquios principales permeables. Engrosamiento de paredes bronquiales y bronquiolares. Dilatación bronquial arrosariada cilíndrica en el lóbulo medio. Numerosos nódulos pulmonares centrolobulillares con morfología de árbol en brote y que predominan en la regiones medias y superiores de ambos pulmones. Trazas de enfisema paraseptal bilateral. Sin derrame pleural, neumotórax ni condensación. No se observan linfonodos mediastínicos mayores a 10 mm. Corazón de tamaño normal. Sin derrame pericárdico. Grandes vasos mediastínicos de trayecto y calibre normal. Ateromatosis con placas parietales calcificadas en aorta y vasos supraaórticos. Cambios degenerativos de columna lumbar, fractura por aplastamiento de T9 y en menor magnitud de T10, T11 y T12. Signos de fractura antigua de arcos posteriores de la 4 costilla derecha y 9 costilla izquierda.. Hígado aumentado de tamaño a expensas principalmente del lóbulo hepático izquierdo y esteatosis difusa

Impresión diagnóstica:
Signos inflamatorios de la vía aérea central y periférica (bronquiolitis infecciosa). Algunas bronquiectasias periféricas en el lóbulo medio. Enfisema paraseptal leve. Ateromatosis aórtica. Hepatomegalia.